Descripción de hallazgos: Se obtiene contraste adecuado de la arteria pulmonar y sus ramas. Tronco de la arteria pulmonar de calibre normal. Ramas arteriales sin defectos de llenado endoluminales hasta ramas segmentarias. . Árbol tráqueo-bronquial principal permeable. Grandes vasos mediastínicos de trayecto y calibre normal. Placas de ateroma calcificadas en aorta torácica. Placa blanda en el origen del tronco arterial braquiocefalico derecho de 2 cm de longitud, ocluyendo aproximadamente un 50% del lumen. Pequeñas zonas de atenuación en vidrio esmerilado, asociado a retículo, de predominio periférico, bilateral, de aspecto inespecifico, la mayoría probablemente solo por fenómenos hipoventilatorios. No se observa derrame pleural. No se observa linfonodos mediastínicos aumentados de tamaño. Corazón aumentado de tamaño.Calcificaciones en arterias coronarias.
Impresión: Examen negativo para TEP. Ateromatosis calcica aortica, de vasos supraaórticos y coronarias.